Hallazgos:
Árbol tráqueo-bronquial principal permeable. No se observan imágenes de condensación. Nódulo subsólido de 5 mm en segmento medial del lóbulo medio (imagen 159). Antes medía 5 mm y era de componente en vidrio esmerilado. No se observan nuevos nódulos pulmonares. Persisten imágenes escasas de enfisema centrolobulillar en lóbulos superiores de predominio a derecha, sin variación significativa. Superficies pleurales y pericardio sin alteraciones. Corazón de tamaño normal. Grandes vasos mediastínicos de calibre y trayecto normales. Ateromatosis cálcica en aorta, arterias coronarias derecha e izquierda y vasos supraaórticos. No se observan linfonodos mediastínicos aumentados de tamaño. No se observan lesiones óseas traumáticas ni infiltrativas. Esteatosis hepática. Quiste renal derecho. Quiste de la cola de páncreas.

Impresión:
Nódulo pulmonar subsólido, de carácter indeterminado, sin cambios significativos que se sugiere mantener en control. Leve enfisema pulmonar. Ateromatosis cálcica aórtica, supraaórticas y coronaria.